TC de tórax

Hallazgos:
Vía aérea central permeable. Dilataciones bronquiales en lóbulos inferiores y língula. Opacidad en vidrio esmerilado peribroncovascular lingular inferior, asociado a retículo y bandas parenquimatosas subpleurales adyacentes. Pequeña opacidad nodular en vidrio esmerilado apical derecha. Retículo subpleural en LM y LSI. Disminución de volumen de ambas bases con bandas parenquimatosas retráctiles periféricas en ambos lóbulos inferiores y en menor medida LM. Leve enfisema paraseptal. Superficies pleurales sin alteraciones. Corazón de tamaño normal. Calcificaciones coronarias. Pericardio fino. Grandes vasos mediastínicos de trayecto y calibre normal. Placas cálcicas parietales en arco aórtico. No se observa adenopatías mediastínicas. Nódulo tiroideo derecho de 32 mm. No se observa lesiones óseas de aspecto agresivo. Disminución de la densidad hepática.

Impresión diagnóstica:
Hallazgos pulmonares atípicos para neumonía por COVID-19. Pudiesen estar en contexto de etapa tardía-secuelar de proceso inflamatorio-infeccioso previo. Leve enfisema pulmonar. Ateromatosis aortocoronaria. Nódulo tiroideo derecho. Esteatosis hepática difusa.